Informe de TC de tórax
Hallazgos: Árbol tráqueo-bronquial principal permeable. Cuerpo extraño metálico con morfología de alfiler en el bronquio del segmento medial del lóbulo inferior derecho. Grandes vasos mediastínicos de trayecto y calibre normal. Pulmones bien insuflados, sin imágenes de condensación ni nódulos. No se observa derrame pleural ni neumotórax. No se observa linfonodos mediastínicos aumentados de tamaño. Corazón de tamaño normal.
Impresión: Cuerpo extraño metálico compatible con alfiler en el bronquio subsegmentario medial del lóbulo inferior derecho.